TC de tórax
Hallazgos: Arbol traqueobronquial principal permeable. Numerosos nódulos de menos de 4 mm., predominando en la periferia de ambos lóbulos inferiores. Opacidad plana en base pulmonar derecha de aspecto atelectásico. No observo adenopatías mediastínicas. Aorta y arteria pulmonar de calibre normal. Corazón de tamaño normal. No hay alteraciones pericárdicas. No hay evidencias de derrame pleural ni pericárdico.
Impresión: Diminutos nódulos pulmonares bilaterales de aspecto inespecifico, se sugiere control con tomografía computada en un año.